TOMOGRAFÍA COMPUTADA DE TÓRAX
HALLAZGOS: Árbol traqueo bronquial principal permeable. Pulmones adecuadamente insuflados. No observo imágenes de condensación. Pequeños nódulos pulmonares bilaterales menores a 3 mm , algunos calcificados, de aspecto inespecífico . Corazón aumentado de tamaño a expensas de ambas aurículas. Calcificaciones en arterias coronarias. Grandes vasos mediastínicos de trayecto habitual y de calibre conservado. Calcificaciones parietales aórticas. No observo linfonodos mediastínicos aumentados de tamaño. El esqueleto torácico no presenta lesiones traumáticas ni infiltrativas evidentes. Espondilosis toraco - lumbar multisegmentaria.
IMPRESIÓN: Pequeños nódulos pulmonares menores a 3 mm, de aspecto inespecífico. Ateromatosis aortica y coronaria. Dilatación biauricular.